Antecedentes clínicos:
CA de bario tratado. Se cuenta con tomografías previas, la última de octubre de 2015.

Hallazgos:
Tráquea y bronquios permeables, de calibre conservado. Atelectasias crónicas basales bilaterales, sin cambios. Persisten los pequeños nódulos pulmonares observados previamente, sin cambios. No se han agregado otros nódulos. No se observa derrame pleural. Aorta torácica y arteria pulmonar de calibre conservados. Corazón de tamaño normal. No se observan adenopatías mediastínicas o hiliares. Estructura ósea sin lesiones.

Impresión diagnóstica:
Examen sin cambios al comparar con estudios previos.